TC de tórax
Hallazgos: Aorta torácica de calibre y trayecto conservados en todos sus segmentos, sin flap de disección, hematomas parietales ni aneurismas, con placas de ateromas calcificadas en el arco y aorta descendente, sin estenosis significativas. Presenta engrosamiento parietal circunferencial del arco y aorta descendente, así como del segmento proximal de la arteria subclavia izquierda, con escaso realce, de menor cuantía que en examen previo, el espesor máximo parietal en la arteria subclavia izquierda era de 3,5 mm y actualmente es de 3,1 mm. No se identifica compromiso inflamatorio del tejido adiposo adyacente. La arteria subclavia izquierda está permeable pero disminuida de calibre. No se identifica engrosamiento parietal significativo en el resto de los vasos supraaórticos. Tronco de la arteria pulmonar de calibre normal, mide 24 mm de diámetro, sin variaciones. Leve dilatación de las arterias bronquiales. Tronco celiaco, arterias mesentérica superior e inferior y arterias renales permeables en su origen, sin áreas de estenosis. Corazón de tamaño normal, con calcificaciones en la válvula mitral. No se observa linfonodos mediastínicos aumentado de tamaño. Árbol traqueo-bronquial principal permeable. Engrosamiento difuso de paredes bronquiales. No se observa focos de condensación ni nódulos pulmonares de carácter sospechoso. Patrón en mosaico bilateral, con opacidades en vidrio esmerilado bilaterales de distribución parcheada, retículo subpleural de predominio basal y algunas bronquiolectasias por tracción, sin panalización. Banda cicatricial en el segmento superior del lóbulo inferior izquierdo. Superficies pleurales y pericárdica sin alteraciones. Hipercifosis dorsal. Esclerosis y fractura por aplastamiento de cuerpos vertebrales L1 y L3, no presentes en el estudio previo. Ascenso de la unión esófago-gástrica, del fondo y parte del cuerpo gástrico, conformando una hernia hiatal. Quistes renales bilaterales.
Impresión: Hallazgos compatibles con vasculitis de grandes vasos, con disminución del engrosamiento parietal respecto examen previo y sin signos tomográficos de actividad. Enfermedad pulmonar difusa con elementos de fibrosis, con patrón inconsistente con UIP. Aparición de fracturas por aplastamiento de cuerpos vertebrales lumbares altos. Hernia hiatal por deslizamiento. Ateromatosis aortica calcificada.